TC DE TÓRAX

HALLAZGOS:
Vía aérea principal permeable. No se observa imágenes de condensación. No se observa derrame pleural. Grandes vasos mediastínicos de calibre normal. Como variante, la arteria vertebral izquierda se origina del arco aórtico. Corazón de tamaño conservado. Linfonodos mediastínicos e hiliares de tamaño normal. Sonda enteral con extremo infradiafragmático.

IMPRESIÓN:
Examen sin evidencias de diseminación intratorácica de enfermedad de base.